TC de tórax

Descripción de hallazgos:
Traquea y bronquios permeables, de calibre normal. No se observan focos de condensación. Pequeño nódulo de 4 mm en el segmento basal posterior izquierdo (imagen 186). Superficies pleurales normales, sin derrame. Aorta torácica y arteria pulmonar de calibre conservado. Aumento de tamaño del VD. No se observan adenopatías hiliares o mediastínicas. Pequeña hernia hiatal por deslizamiento. No se identifican lesiones óseas.

Impresión diagnóstica:
Pequeño nódulo pulmonar izquierdo inespecífico. Dilatación del VD.